TC de tórax
Hallazgos: Vía aérea principal permeable. Pequeño divertículo traqueal posterolateral derecho. Engrosamiento difuso de las paredes bronquiales. Moderado derrame pleural bilateral, con densidad de agua, sin signos de loculación, mayor a derecha. Enfisema pulmonar centrolobulillar moderado. Leve engrosamiento septal liso pulmonar bilateral. No se observa nódulos de morfología sospechosa. Atelectasia parcial de los lóbulos inferiores. No se observaron lesiones óseas de carácter agresivo. Grandes vasos mediastínicos de calibre conservado. Extensas calcificaciones parietales aórticas y en troncos supraaórticos. Corazón de tamaño no valorable. Calcificaciones coronarias. No se observa derrame pericárdico. Tiroides aumentada de tamaño, con nódulos parcialmente calcificados bilaterales. No se identificaron adenopatías.
Impresión diagnóstica: Moderado derrame pleural bilateral, mayor a derecha. Ateromatosis aortocoronaria. Enfisema pulmonar. Algunos signos de edema pulmonar. Bocio nodular.